Hallazgos:
Árbol traqueo bronquial principal permeable. Parénquima pulmonar de estructura conservada, sin focos de condensación. Banda atelectásica basal izquierda. En los ápices se observan algunas opacidades nodulares de aspecto benigno. Opacidad nodular de 8 mm en vidrio esmerilado en el lóbulo medio. Superficies pleurales sin alteraciones. Grandes vasos mediastínicos de calibre normal. Calcificaciones parietales aórticas. Corazón de tamaño normal. Pericardio sin alteraciones. Linfonodos mediastínicos de tamaño normal Cambios degenerativos columna dorsal. Nódulo tiroideo de 29 mm. Litiasis renal derecha de 3 mm y cicatriz renal derecha.

Impresión:
No se observan signos de patología pulmonar intersticial. Tenue nódulo pulmonar en vidrio esmerilado de naturaleza indeterminada. Ateromatosis calcica aortica. Nódulo tiroideo. Litiasis renal derecha.